Informe de TC de tórax
Hallazgos: Árbol traqueo-bronquial principal permeable. No se observa imágenes de condensación. Patrón de atenuación en mosaico pulmonar bilateral y focos de vidrio esmerilado en los lóbulos superiores, presentes desde 2014. No se observa signos de fibrosis pulmonar. Corazón de tamaño aumentado. Leve derrame pericárdico. Tronco de la arteria pulmonar de calibre aumentado, mide 44 mm. Aorta de trayecto y calibre normal. Aumento de calibre de la vena cava inferior. No se observa linfonodos mediastínicos mayores de 10 mm. Esqueleto torácico sin lesiones traumáticas ni infiltrativas evidentes. Contenido hiperdenso en el lumen vesicular. Algunos linfonodos levemente aumentados de tamaño en el retroperitoneo.
Impresión: Examen sin evidencia de enfermedad pulmonar intersticial. Signos de hipertensión pulmonar Leve derrame pericárdico.